Informe de TC de tórax
Hallazgos: Árbol traqueo-bronquial principal permeable. Persiste leve dilatación bronquial en los lóbulos inferiores. No se identifica imágenes de condensación. Pequeño nódulo lingular de 3 mm sin cambios (imagen 105). Atelectasia parcial bibasal. Leve derrame pleural izquierdo. Pericardio sin alteraciones. Corazón de tamaño conservado. Calcificaciones coronarias. Grandes vasos mediastínicos de calibre normal. No se observa linfonodos mediastínicos aumentados de tamaño. Reservorio de quimioterapia en región pectoral derecha con extremo distal del catéter en vena cava superior. Pequeños nódulos hipodensos tiroideos bilaterales. No se identifica lesiones óseas infiltrativas ni destructivas. Leve disminución de altura anterior del cuerpo vertebral T5 de similar cuantía.
Impresión: Pequeño nódulo pulmonar lingular sin cambios. Leve derrame pleural izquierdo. Ateromatosis aortocoronaria. Nódulos tiroideos bilaterales.